Tomografía computada de tórax
Hallazgos: Hematoma intramural que se extiende desde el istmo hasta la altura de las venas pulmonares superiores con extensión retrograda a la arteria subclavia izquierda y la pared derecha del tronco braquicefálico sin estenosis de su lumen. No se observa áreas de disección clásica. La aorta ascendente presenta un diámetro de 4 cm. La aorta descendente mide 3,8 en su tercio proximal, 3,7 cm a nivel de su tercio medio y 3 cm a nivel de la unión tóraco abdominal. Existe una saculación de 4 x 4 mm el la cara lateral derecha de aorta, a nivel del cuerpo vertebral D8, en relación a un área de engrosamiento hipodenso de la pared aórtica, sin relación al hematoma intramural y sin las características de una ulcera penetrante, que puede corresponder a un espacio entre dos placas ateromatosas o bien a una placa ateromatosa ulcerada. Calcificaciones parietales aorticas escasas. No se observa defectos de llene a nivel de las ramas de la arteria pulmonar, la que mide 28 mm de diámetro a nivel del tronco. Árbol tráqueo-bronquial principal permeable. Pulmones bien insuflados, sin sombras de condensación ni nódulos. No se observa derrame pleural. No se observa linfonodos mediastínicos aumentados de tamaño. Corazón de tamaño normal. Se observa dos arterias renales izquierdas accesorias. A nivel subcapsular de los segmentos hepáticos V-VI se observa un quiste simple de 10 mm. Quistes parapiélicos renales izquierdos de hasta 22 mm.
Impresión diagnóstica: Hematoma intramural tipo B de Stanford con extensión retrograda a la arteria subclavia izquierda y la pared derecha del tronco braquicefálico sin estenosis de su lumen.